Descripción de hallazgos: Se logra suficiente contraste a nivel de arteria pulmonar y ramas segmentarias. Acentuada captación de contraste en vasos venosos cervicales, en contexto de trombosis venosa del tronco braquiocefálico derecho y vena yugular. No se observan defectos de llene en la circulación pulmonar sugerente de trombos. Arteria pulmonar a nivel de la bifurcación aumentada de calibre, con diámetro de 34 mm. Corazón aumentado de tamaño a expensas de cavidades derechas y aurícula izquierda. Desviación de septo y relación VD/VI mayor a 1. Hipertrofia del VD. Reflujo venoso que alcanza hasta las venas hepáticas. Calcificaciones en el plano valvular aórtico y mitral. Calcificaciones coronarias. Grandes vasos mediastínicos permeables. Troncos arteriales supraaórticos elongadas. Origen común de las arterias carótidas comunes como variante anatómica. Placas de ateroma con calcificaciones parietales aórticas y del tronco braquiocefálico. Arterias bronquiales de calibre normal. No se observa linfonodos mediastínicos aumentados de tamaño. No se observa derrame pleural. Árbol tráqueo-bronquial principal permeable. Paredes bronquiales engrosadas en forma bilateral, leve. Enfisema centrolobulillar y paraseptal en campos pulmonares superiores. Atelectasias subsegmentarias en ambos lóbulos inferiores. No se observan focos de condensación ni nódulos pulmonares mayores de 4 mm. Pequeños nódulos centrolobulillares agrupados en el segmento apical del lóbulo superior derecho. Signos de osteodistrofia renal. Fractura por acuñamiento del octavo y noveno cuerpo vertebral con leve retroproyección hacia el canal raquídeo. Riñones con cambios quísticos y calcificaciones.
Impresión diagnóstica: Examen negativo para tromboembolismo pulmonar. Signos de hipertensión pulmonar. Cardiomegalia a expensas de cavidades derechas. Secuelas de trombosis venosa con estenosis de tronco braquiocefálico y vena yugular derecha. Ateromatosis cálcica aorto-coronaria. Enfisema pulmonar. Osteodistrofia renal. Fracturas de cuerpos vertebrales.